Descripción de hallazgos: Árbol traqueo-bronquial principal permeable. No se observa focos de condensación . No se observan nódulos mayores de 5 mm. Opacidad nodular en la língula de 6 mm. Bandas atelectásicas subsegmentarias en la língula. Superficies pleurales normales. Corazón de tamaño normal. Grandes vasos mediastínicos de calibre y trayecto conservados. No se observan linfonodos mediastínicos mayores a 10 mm. Linfonodos calcificados en región interlobar izquierda. Esqueleto torácico no se observa lesiones óseas infiltrativas ni traumáticas.
Impresión: Examen sin hallazgos significativos